Hallazgos: Tráquea y bronquios principales permeables. Campos pulmonares bien expandidos. Opacidad del segmento basal anterior del lóbulo inferior derecho de 1.6 cm. que puede corresponder a un área de infarto o hemorragia pulmonar. Arteria pulmonar de calibre normal. Aorta torácica sin alteraciones. Múltiples defectos de llene en las arterias pulmonares, que comprometen ramas principales derecha e izquierda con extensión a ramas segmentarias y subsegmentarias de lóbulos inferiores y superiores en forma bilateral. No hay derrame pleural ni pericárdico. No hay adenopatías mediastínicas.
Impresión diagnóstica: Tromboembolismo pulmonar multisegmentario bilateral. Area de compromiso parenquimatoso de lóbulo inferior derecho que puede corresponder a zona de infarto o hemorragia.